TC de tórax
Hallazgos: Árbol tráqueo-bronquial principal permeable. Opacidad apical en el LSD, irregular, heterogénea, con broncograma aéreo, parcialmente calcificada y que mide 28 x 25 mm en sus diámetros mayores, sin cambios significativos respecto a examen anterior. Enfisema paraseptal de predominio en ambos lóbulos superiores sin variaciones. No han aparecido nódulos de aspecto sospechosos. Superficie pleural y pericárdica sin alteraciones. Linfonodos mediastínicos e hiliares de tamaño normal. Algunos de ellos calcificados. Nódulo sólido mediastínico anterior de 10 mm sin cambios. Grandes vasos mediastínicos de trayecto y calibre normal. Corazón de tamaño normal. Esqueleto óseo sin lesiones destructivas. Cambios degenerativos de la columna dorsal.
Impresión: Opacidad apical del LSD de aspecto cicatricial sin cambios significativos respecto a examen previo. Nódulo sólidos mediastínico anterior estable en tamaño. Enfisema pulmonar. Resto del estudio sin otros cambios significativos para consignar.